TC de tórax

Descripción de hallazgos:
Árbol traqueo-bronquial principal permeable. Bronquiectasias cilíndricas en el lóbulo medio, con áreas de impactación mucosa y disminución de volumen de éste. Bronquiolectasias cilíndricas en lóbulos superior e inferior derechos. Pulmones sin imágenes de condensación ni nódulos sospechosos. Superficies pleurales y pericardio sin alteraciones. Corazón levemente aumentado de tamaño, con crecimiento del VD. Grandes vasos mediastínicos de trayecto y calibre normales. Placas ateromatosas calcificadas aórticas, de vasos supraaórticos y coronarios. No se observa linfonodos mediastínicos aumentados de tamaño. Esqueleto torácico sin lesiones traumáticas ni infiltrativas. Cambios degenerativos multisegmentarios vertebrales y leve retrolistesis de L1 sobre L2. Pequeña hernia hiatal por deslizamiento. Riñón izquierdo aumentado de tamaño, con un gran quiste de aspecto simple de 8 cm.

Impresión:
Bronquiectasias derechas, mayor en el lóbulo medio. Cardiomegalia leve. Ateromatosis aórtica y coronaria. Pequeña hernia hiatal.